TC de tórax

Descripción de hallazgos:
Árbol traqueo-bronquial principal permeable. Engrosamiento bronquial y bronquiolar bilateral. Sin imágenes de condensaciones. Opacidades centrolobulillares y en vidrio esmerilado de predominio en ambos lóbulos superiores. Leve enfisema centrolobulillar y paraseptal, sin cambios significativos. Nódulo sólido de 3 mm en el segmento medial del lóbulo medio (imagen 224), sin cambios. Dos nódulos sólidos de 6 mm en el segmento anterior del LSI (imagen 123 y 144), sin cambios. Dos nódulos subpleurales de 4 mm y 5 mm en segmento posterior del LSD (imagen 87) y en el segmento anterior del LSI (imagen 123), sin cambios. Opacidad nodular de 3 mm en relación a cisura menor (imagen 157), compatible con linfonodo intrapulmonar. Pleura y pericardio sin alteraciones. Corazón de tamaño normal. Grandes vasos mediastínicos de calibre y trayecto normales. Ateromatosis en la pared aórtica. No se observa linfonodos mediastínicos ni axilares aumentados de tamaño. Esqueleto torácico sin lesiones destructivas ni infiltrativas. Cambios degenerativos de columna dorsal.

Impresión diagnóstica:
Pequeños nódulos pulmonares, estables. Enfisema pulmonar. Signos tomográficos de bronquiolitis respiratoria. Ateromatosis aórtica.